Descripción de hallazgos: Árbol traqueo bronquial principal permeable. Corazón de tamaño normal. No se identifica derrame paricárdico. Aorta y tronco supraaórticos principales permeables, de calibre conservado. Persisten adenopatías mediastínicas paratraqueales e hiliares, sin cambios significativos de tamaño. Los focos de condensación pulmonares han disminuido de tamaño en forma significativa, persistiendo solo algunas densidades lineales residuales. Nódulos pulmonarse sólidos bilaterales, de igual tamaño, sin evidenciar aparición de nuevos nódulos. No observo derrame pleural ni neumotórax.
Impresión: Remisión de los focos de condensación. Nódulos sólidos pulmonares bilaterales de naturaleza indeterminada, sin cambios respecto a estudio previo.